TC de tórax
Descripción de hallazgos: Tráquea y bronquios principales permeables. Fenómenos hipoventilatorios en bases pulmonares. No hay focos de condensación ni nódulos sospechosos. El mediastino muestra normal configuración de los vasos y del corazón, sin adenopatías. No hay derrame pleural ni pericárdico.
Impresión: Sin evidencias de diseminación torácica de primario conocido.